Informe de TC de tórax
Descripción de hallazgos: Obs. tromboembolismo pulmonar. HALLAZGOS: Examen técnicamente adecuado, con buena opacificación de la arteria pulmonar y sus ramas. Defectos de llene central asociados a dilatación del vaso, en el origen de las arterias de los segmentos anteromedial, lateral y posterior del lóbulo inferior izquierdo y de los segmento anterior y subsegmentario lateral del lóbulo inferior derecho. Tronco de la arteria pulmonar de 26 mm de diámetro. Grandes vasos mediastínicos sin alteraciones. Cámaras cardiacas de tamaño conservado, con relación VD/VI < 1. No se observa derrame pleural ni pericárdico Adenopatía subcarinal de 10 mm. Árbol traqueo-bronquial principal permeable. No se identifica foco de condensación ni nódulos pulmonares de aspecto sospechoso. Esqueleto torácico sin lesiones óseas destructivas.
Impresión: Signos de tromboembolismo pulmonar segmentario y subsegmentario en ambos lóbulos inferiores, sin signos de sobrecarga de ventrículo derecho. Adenopatía subcarinal, indeterminada.